HALLAZGOS: Tráquea y bronquios principales permeables. Pulmones sin imagen de condensación ni nódulos mayores de 5 mm. Enfisema pulmonar centrolobulillar bilateral de predominio en lóbulos superiores. Superficies pleurales y pericardio sin alteraciones. Corazón de tamaño normal. Grandes vasos mediastínicos de trayecto y calibre conservado. Linfonodos retrotraqueal derecho de 8 mm, inespecífico. Esqueleto torácico sin lesiones óseas traumáticas ni destructivas Reservorio de quimioterapia en región pectoral derecha con catéter con extremo distal en vena cava superior.
IMPRESIÓN DIAGNÓSTICA: Examen sin evidencia de metástasis torácica de neoplasia conocida. Enfisema pulmonar.